Informe de TC de tórax

Hallazgos:
Tráquea y bronquios principales permeables. Moderado derrame pleural bilateral, con leve mayor compromiso a derecha, sin signos de loculación. Atelectasias bilaterales, de predominio en la língula, y atelectasias parciales de ambos lóbulos inferiores. Aumento de tamaño de la aurícula izquierda. CA excluido la orejuela izquierda. Derrame pericárdico ubicado hacia posterior y lateral adyacente al VI de 20 mm de espesor, con densidad de hasta 39 UH. El grosor del pericardio en en relación al ápex y la pared ventricular derecha normal, con escasa cantidad líquido a este nivel. No se observan calcificaciones. La pared del VD no presenta alteraciones en su morfología y la aurícula derecha es de tamaño normal. Leve aumento de densidad y líquido en el mediastino, postquirúrgico. No se observa gas. Marcapasos con electrodos epicárdicos ubicados en la pared lateral de la aurícula derecha y adyacente al surco atrio ventricular izquierdo. Arteria pulmonar y aorta de calibre conservado. Troncos supraaórticos permeables. Linfonodos mediastínicos e hiliares de tamaño normal. Esófago de grosor conservado. Suturas metálicas esternales sin signos de dehiscencia. Fractura de la cuarta costilla izquierda.

Impresión:
Derrame pericárdico ubicado hacia posterior y adyacente al VI, con algún grado de contenido hemático. No se observan signos de sangramiento activo. Prótesis valvulares sin signos de complicación. Aurícula izquierda aumentada de volumen con exclusión quirúrgica de la orejuela izquierda. Moderado derrame pleural bilateral y atelectasia pasiva